Informe de TC de tórax
Antecedentes clínicos: Insuficiencia cardíaca. Fibrilación auricular. Obs fibrosis pulmonar.
Descripción de hallazgos: Tráquea y bronquios permeables. Signos de enfermedad pulmonar fibrosa, caracterizado por extensa panalización y bronquiectasias por tracción de predominio inferior y periférico. Su distribución es parcheada alternando áreas normales, con zonas de reticulado o franca fibrosis. No se observan focos de condensación ni nódulos sospechosos. Escasas opacidades de ocupación alveolar, periféricas. Enfisema pulmonar de predominio centrolobulillar en las regiones superiores. Leve derrame pleural derecho. Aorta torácica de trayecto y calibre normal. Placas de calcio en la pared aórtica y en arterias coronarias. Aumento de calibre de la arteria pulmonar, mide 35 mm en el tronco. Corazón aumentado de tamaño. Calcificaciones en el anillo la válvula mitral. Linfonodos mediastínicos levemente aumentados de tamaño. Hernia hiatal por deslizamiento con gran parte del estómago en el tórax. No se observan lesiones óseas.
Impresión: Enfermedad pulmonar intersticial fibrosa con patrón consistente con neumonía intersticial usual (UIP). Enfisema pulmonar. Cardiomegalia. Aumento de calibre de la arteria pulmonar Hernia hiatal.